INFORME DE TC DE TÓRAX

HALLAZGOS:
Árbol traqueo-bronquial principal permeable. No se observan focos de condensación ni nódulos sospechosos. Superficies pleurales y pericardio sin alteraciones. Corazón de tamaño normal. Grandes vasos mediastínicos de trayecto y calibre conservados. Linfonodos mediastínicos e hiliares de tamaño normal. Esófago parcialmente colapsado. No se observan lesiones evidentes. Esqueleto óseo sin evidencia de lesiones infiltrativas.

IMPRESIÓN DIAGNÓSTICA:
Examen sin hallazgos significativos.